Tomografía computada de tórax

Hallazgos:
Árbol tráqueo-bronquial principal permeable. Grandes vasos mediastínicos de trayecto y calibre normal. Leve ateromatosis en el arco aórtico. Múltiples nódulos bilaterales de distribución difusa, con significativa disminución en número y tamaño respecto a control previo. Actualmente se localizan predominantemente en ápices y segmentos basales de LII. A modo de ejemplo un nodulo medial del LSI mide 50 mm vs 54 mm en examen previo, y un nodulo de segmento lingular inferior mide 18 mm vs 19 mm en previo. No hay lesiones nuevas en los pulmones, en especial no se ve lesiones cavitadas. Las adenopatías mediastínicas y axilares presentan disminución de tamaño y número. Las mayores se ubican actualmente en región axilar midiendo 33 mm a izquierda y 26 mm a derecha, vs 36 y 37 mm respectivamente en previo. No se observa derrame pleural. Corazón de tamaño normal. Nódulos tiroideos calcificados. Cateter venoso con extremo distal en vena cava superior. Reservorio de quimioterapia en tejido subcutáneo de región pectoral derecha.

Impresión:
Disminución de número y tamaño de nódulos pulmonares. Disminución del número y tamaño de adenopatías axilares y mediastínicas. Ateromatosis aórtica. Nódulos tiroideos calcificados.